Hallazgos: Vía aérea principal permeable. Secreciones en bronquio fuente derecho. No se observa focos de condensación. Nódulos pulmonares sólidos de 4 mm en el segmento medial del lóbulo medio (146) y de 6 mm en el segmento basal anteromedial del lóbulo inferior izquierdo. No se observa derrame pleural. Grandes vasos mediastínicos de calibre normal. Calcificación en el origen de arteria subclavia izquierda. Corazón de tamaño normal, no se observa derrame pericárdico. No se identificaron adenopatías. Sin lesiones óseas de carácter agresivo. Disminución difusa de la densidad hepática.
Impresión: Nódulos pulmonares bilaterales de naturaleza indeterminada. Esteatosis hepática difusa.